Informe de TC de tórax
Descripción de hallazgos: Vía aérea principal permeable. Algunas secreciones mucosas en el bronquio para el lóbulo inferior izquierdo. Condensaciones bibasales, a derecha laminar con aspecto de atelectasia pasiva. No se observan nódulos pulmonares mayores de 3 mm. Derrame pleural bilateral mayor a izquierda, el cual presenta distribución que hace sugerente derrame tabicado, ademas presenta realce de la pleura parietal. Como variante anatómica se observa subclavia derecha aberrante. Vasos mediastínicos de calibre normales. Corazón de tamaño normal. Calcificación de arterias coronarias. No se observa derrame pericárdico. No se observan linfonodos mediastínicos mayores de 10 mm. Sonda enteral con extremo distal infradiafragmático. Alambre de esternotomía continuos. No se observan alteraciones del esqueleto óseo. Partes blandas de pared torácica de aspecto edematoso.
Impresión: Foco de condensación del lóbulo inferior izquierdo. Derrame pleural bilateral. Las características del derrame a izquierda sugieren que se trata de exudado.